TC DE TÓRAX
HALLAZGOS: Artefacto por movimiento respiratorio, que disminuye la calidad de imagen. Vía aérea principal permeable, de calibre normal. No se observa focos de condensación. Pequeños nódulos pulmonares bilaterales sólidos de hasta 6 mm (4). Algunas bandas parenquimatosas bibasales de aspecto atelectásico. Mínimo enfisema pulmonar centroacinar. Grandes vasos mediastínicos permeables y de calibre normal. Placas de ateroma calcificadas y no calcificadas aórticas y en troncos supraaórticos, en el arco algunas no calcificadas de superficie ulcerada. Corazón aumentado de tamaño, con dilatación de las aurículas, no se observa derrame pericárdico. Adenopatías supraclaviculares izquierdas dispuestas en conglomerado, la mayor delimitable de aproximadamente 26 mm, determinan compresión de la vena yugular interna ipsilateral. Adenopatía retrocrural derecha de 16 mm en el eje menor, de baja densidad. Superficie pleural lisa, sin derrame. Marcapasos en pared torácica anterior izquierda, con extremos de electrodos en orejuela derecha y tercio apical sesptal del VD. No se observa lesiones óseas de aspecto agresivo.
IMPRESIÓN DIAGNÓSTICA: Adenopatías supraclaviculares izquierdas y retrocrural derecha. Cardiomegalia. Ateromatosis aórtica y de troncos supraaórticos. Pequeños nódulos pulmonares bilaterales de naturaleza indeterminada. Mínimo enfisema pulmonar.